TOMOGRAFÍA COMPUTADA DE TÓRAX

ANTECEDENTE CLINICO: liposarcoma dorsal operado. Nodulo pulmonar de 3 mm en control. Pequeño nódulo de 3 mm en el segmento lateral del lóbulo medio, sin cambios con respecto a controles previos. No han aparecido otros nódulos pulmonares. El árbol traqueo bronquial principal se observa permeable. No se observa linfonodos mediastínicos aumentados de tamaño. Cámaras cardiacas de tamaño normal.

IMPRESIÓN:
Pequeño nódulo pulmonar del lóbulo medio de aspecto benigno (sin variaciones en cuatro años de seguimiento).